TC de tórax

Descripción de hallazgos:
Artefacto por movimiento cardíaco. Examen con buena opacificación de la arteria pulmonar y sus ramas. Se identifica dilatación y múltiples defectos de llene central en el árbol arterial pulmonar compatibles con trombos, localizados en la arteria pulmonar derecha con extensión hacia ramas lobares, segmentarias y subsegmentarias derechas. A izquierda se identifican en ramas para el lóbulo superior y língula. Tronco de la arteria pulmonar de 25 mm de diámetro. Cámaras cardiacas presenta dilatación ventricular derecha, con relación VD/VI mayor a 1. Pericardio sin alteraciones. Restantes vasos mediastínicos sin alteraciones. No se observa linfonodos mediastínicos aumentados de tamaño. Árbol traqueo-bronquial principal permeable. Pulmones con finas bandas atelectásicas en bases pulmonares. No se observa imágenes de condensación ni nódulos pulmonares mayores de 4 mm. Esqueleto torácico sin lesiones traumáticas ni infiltrativas evidentes.

Impresión:
Tromboembolismo pulmonar agudo bilateral con algunos signos de sobrecarga ventricular derecha.